Descripción de hallazgos: Árbol tráqueo-bronquial principal permeable. Grandes vasos mediastínicos de trayecto y calibre normal. Calcificaciones parietales aórticas y anillo valvular mitral. Pulmones bien insuflados, sin sombras de condensación. Nódulos menores de 2 mm en el segmento anteroposterior del lóbulo superior izquierdo y segmento basal lateral del lobulo inferior derecho. En el segmento basal posterior del lobulo inferior derecho se observa una banda densa de aspecto cicatricial, provocando retracción del tejido adiposo extrapleural. No se observa derrame pleural. Linfonodo paratraqueal derecho, de características inespecíficas. Aumento de tamaño de camaras cardiacas izquierdas.
Impresión: Nódulos pulmonares, de características indeterminadas. Ateromatosis cálcica aortica.